Informe de TC de tórax

Hallazgos:
Árbol traqueo bronquial principal permeable, asociado a algunos defectos de llene endoluminales, sugerentes de secreciones. No se observan imágenes de condensación. Nódulos pulmonares bilaterales, ubicados en segmento basal lateral del lóbulo inferior derecho de 6 mm, segmento anterior del lóbulo superior izquierdo de 5 mm, segmento superior del lóbulo inferior izquierdo de 6 mm y segmento basal antero-medial de 8 mm, todos ellos sin cambios significativos con respecto a examen previo. Algunos nódulos subpleurales adosados, ya descritos en examen previo, sin cambios. No se observan derrame pleural ni neumotórax. Aorta ascendente mide 34 mm. tronco de arteria pulmonar mide 30 mm. Escasas placas de ateroma calcificadas en arco aórtico. Linfonodos mediastínicos, el mayor de ellos paratraqueal derecho de 9 mm. Linfonodo hiliar derecho de 8 mm, impresiona estable con respecto a examen previo. Corazón de tamaño normal. No se observa derrame pericárdico. Hernia hiatal por deslizamiento. Lesión hipondensa redondeada en tercio medio del riñón derecho, de aspecto quístico. Adenoma ssrr izquierdo, sin cambios. Lesión de aspecto lítico, con trabeculado óseo de predominio vertical a nivel del cuerpo de T6, compatible con hemangioma.

Impresión:
Control de nódulos pulmonares, sin cambios significativos con respecto a examen previo. Adenopatía hiliar derecha, sin cambios significativos. Ateromatosis cálcica aórtica.